Descripción de hallazgos: Arbol traqueobronquial principal permeable. En el parénquima pulmonar destaca tenue aumento de la densidad en “vidrio esmerilado” en lóbulo inferior izquierdo, que pudiera reflejar un foco infeccioso o bien fenómeno de aspiración. Nódulo pulmonar en segmento basal lateral del lóbulo inferior derecho, de 3 mm. No observo masas pulmonares. No hay adenopatías mediastínicas. Aorta con calcificaciones a nivel de la aorta ascendente, no se observan otras alteraciones. Arteria pulmonar de calibre normal. Corazón de tamaño normal. No hay derrame pleural ni pericárdico. Superficies pleurales normales.
Impresión diagnóstica: Pequeño nódulo pulmonar indeterminado en el lóbulo inferior derecho. Discreto aumento de la densidad en vidrio esmerilado de lóbulo inferior izquierdo, pudiera reflejar fenómeno infeccioso por aspiración.